Tomografía computada de tórax

Descripción de hallazgos:
Artefacto de movimiento que limita técnicamente el examen. En estas condiciones: Árbol traqueo-bronquial principal permeable. Opacidades de atenuación en vidrio esmerilado difusas bilaterales, con algunos focos de relleno alveolar en ambos lóbulos inferiores. Nódulos pulmonares sólidos 6 y 5 mm en el segmento lateral del lóbulo medio. Leve derrame pleural bilateral, con componente intracisural a derecha. Pericardio sin alteraciones. Corazón de tamaño normal. Calcificaciones coronarias. Aorta de calibre normal. Ateromatosis cálcica aórtica marginal y de vasos supra aórticos. Aumento de calibre del tronco de la arteria pulmonar. Mide hasta 34 mm. Linfonodos paratraqueales inferiores, para aórticos, en la ventana aorto-pulmonar e hiliares bilaterales aumentados de tamaño hasta 12 mm. Esqueleto torácico sin lesiones traumáticas ni infiltrativas evidentes.

Impresión:
Focos de atenuación en vidrio esmerilado difuso bilateral con algunas áreas focales de relleno alveolar en ambas bases pulmonares. Dentro de los diagnósticos diferenciales considerar origen inflamatorio-infeccioso. Considerar germen atípico. Nódulos pulmonares sólidos del lóbulo medio.. Leve derrame pleural bilateral. Adenopatías mediastínicas e hiliares bilaterales. Ateromatosis cálcica aorto-coronaria y de vasos supra aórticos. Aumento de calibre del tronco de la arteria pulmonar.